Tomografía computada de tórax

Hallazgos:
Adecuada opacificación de la arteria pulmonar y sus ramas. No se observan defectos de llene en el árbol arterial pulmonar compatibles con trombos. Tronco de la arteria pulmonar mide 28 mm. Cámaras cardíacas de tamaño conservado, con relación VD VI menor a 1. Ateromatosis cálcica arterias coronarias. Leve derrame pericárdico. Aorta de trayecto y calibre normales. Ateromatosis cálcica de la aorta y vasos supraaórticos. Catéter venoso subclavio izquierdo con extremo distal en vena innominada. Derrame pleural bilateral, laminar. No se observan adenopatías mediastínicas. Linfonodos mediastínicos calcificados. Tráquea y bronquios principales permeables. Cánula de traqueostomía bien posicionada. Artefacto por movimiento respiratorio que degrada la calidad de imagen. No se observan focos de condensación. Opacidades reticulares periféricas, mayor en lóbulos superiores en región media, sin cambios. Esqueleto torácico sin lesiones infiltrativas. Hernia hiatal. Nódulo tiroideo izquierdo de 6 mm, sin cambios. Sonda enteral avanzada en abdomen.

Impresión diagnóstica:
Examen sin evidencias de tromboembolismo pulmonar. Signos de enfermedad pulmonar fibrosante, sin cambios significativos respecto a estudio previo. Derrame pleural bilateral, laminar. Minimo derrame pericardico. Resto del examen sin cambios.